Hallazgos: Se logra adecuado contraste a nivel de arteria pulmonar y ramas segmentarias. No se observan defectos de llene sugerentes de trombos. Arteria pulmonar a nivel de la bifurcación de calibre normal. Cámaras cardiacas de tamaño normal, sin desviación de septo y con relación VD/VI menor a 1. Árbol tráqueo-bronquial principal permeable. Grandes vasos mediastínicos de trayecto y calibre normal, con calcificaciones en el arco aórtico Pulmones bien insuflados, sin imágenes de condensación. Múltiples nódulos sin cambios respecto a examen previo. Opacidades lineales reticulares en base pulmonar izquierda., con algunas bronquilectasias con tracción. Imágenes parcheadas bilaterales de vidrio esmerilado, mayor en los ápices pulmonares. No se observa derrame pleural. Adenopatías paracardiacas, la mayor de 10 mm. Adenopatias hiliares izquierdas.
Impresión diagnóstica: Examen negativo para tromboembolismo pulmonar. Múltiples nódulos pulmonares y adenopatía epipericardica compatibles con implantes secundarios. Opacidades lineales reticulares en base pulmonar izquierda, con algunos elementos de fibrosis. Opacidad en vidrio esmerilado parcheada, con características indeterminadas.